Tomografía computada de tórax

Descripción de hallazgos:
Vía aérea principal permeable. No se observan focos de condensación. Atelectasia parcial de los lóbulos inferiores y atelectasias subsegmentarias en los restantes lóbulos. Bandas parenquimatosas bibasales asociadas a dilatación bronquial. Nódulos sólidos bilaterales, los mayores de 4 mm ubicados en los segmentos anterior y posterior del lóbulo superior derecho (imagen 124), anterior del lóbulo superior izquierdo (imagen 125) y basal lateral del lóbulo inferior derecho (imagen 230). Nódulo de 8 mm en la língula con calcificaciones puntiformes centrales confluentes (imagen 176). Leve derrame pleural bilateral no loculado, algo mayor a derecha. Oclusión crónica de la vena braquiocefálica derecha en toda su extensión, de aproximadamente 80% y 26 mm de longitud. Oclusión crónica del aspecto distal de la vena subclavia derecha con lumen filiforme, de aproximadamente 80% y 8 mm de longitud. Se asocian a colaterales yugulares bilaterales e intercostales derechas, con prominencia del arco de la vena ácigos. Venas yugulares internas, subclavia y braquiocefálica izquierdas, y cava superior permeables, de calibre normal. Arteria pulmonar de calibre normal, mide 28 mm, permeable. Aorta permeable, de calibre normal. Ateromatosis aóritca y de vasos supraaórticos, con pequeñas placas complejas en el arco, porción torácica descendente y abdominal infrarrenal. Corazón levemente aumentado de tamaño. Ateromatosis coronaria y calcificación valvular aórtica. No se observa derrame pericárdico significativo. Ganglios mediastínicos y axilares levemente aumentados de tamaño. No se observan lesiones óseas de aspecto agresivo. Fractura antigua del aspecto anterior de la cuarta costilla izquierda. Tiroides aumentada de tamaño. Catéter de hemodiálisis subdiafragmático, con extremo distal en aurícula derecha (orejuela). Marcapasos en región pectoral izquierda, con extremos distales de sus electrodos en aurícula y ventrículo derechos. Vesícula no visualizada. Dilatación de la vía biliar de hasta 10 mm en el colédoco intrapancreático, sin causa evidente. Riñones disminuidos de tamaño, con cicatrices y lesiones quísticas bilaterales. Páncreas de tamaño normal, con mínima dilatación del Wirsung de hasta 4 mm y lesiones quísticas de hasta 14 mm en la cabeza.

Impresión:
Oclusión crónica de la venas subclavia en su aspecto distal y braquiocefálica derechas, ambas con estenosis de un 80%, junto con circulación colateral. Ateromatosis aortocoronaria, de vasos supraaórticos y calcificación valvular aórtica. Placas de ateroma complejas en el arco y aorta descendente. Leve derrame pleural bilateral no loculado. Atelectasia parcial pasiva de los lóbulos inferiores. Leve cardiomegalia global.